Informe de TC de tórax

Hallazgos:
Árbol traqueo-bronquial principal permeable. Leve enfisema paraseptal de predominio en lóbulos superiores. Derrame pleural bilateral moderado, mayor a izquierda, que determina atelectasia de los segmentos basales posteriores del lóbulo inferior derecho y atelectasia lobar inferior izquierda. Pequeñas opacidades en vidrio esmerilado en segmentos anteriores de lóbulos superiores y lóbulo medio. No se observa nódulos sospechosos. Superficies pleurales y pericardio sin alteraciones. Corazón de tamaño normal. Calcificaciones en los velos de la válvula aórtica. Grandes vasos mediastínicos de calibre y trayecto conservado. Catéter yugular derecho con extremo distal en vena cava superior. No se observa adenopatías mediastínicas. Sonda en esófago torácico con extremo distal en estómago. Algunos cambios degenerativos en columna dorsolumbar. Esqueleto torácico sin lesiones destructivas evidentes. Catéter central izquierdo con extremo distal en vena innominada.

Impresión:
Pequeñas opacidades en vidrio esmerilado en lóbulos superiores y lóbulo medio de probable origen inflamatorio. Derrame pleural bilateral moderado, mayor a izquierda. Leve enfisema pulmonar. Atelectasia de lóbulos inferiores.